TOMOGRAFÍA COMPUTADA DE TÓRAX
HALLAZGOS: Árbol tráqueo-bronquial principal permeable. Grandes vasos mediastínicos de trayecto y calibre normal. Aterosclerosis aórtica y coronaria. Pulmones bien insuflados, sin imágenes de condensación ni nódulos sospechosos. No se observa derrame pleural. No se observa linfonodos mediastínicos aumentados de tamaño. Corazón levemente aumentado de tamaño.
IMPRESIÓN: Examen sin hallazgos sugerentes de diseminación secundaria en el tórax.